INFORME DE TC DE TÓRAX

DESCRIPCIÓN DE HALLAZGOS:
Tráquea y bronquios principales permeables. Leve enfisema paraseptal que predomina en lóbulos superiores. No observo derrame ni nódulos pleurales. Pequeño nódulo pulmonar paracisural en la cisura menor derecha, de 5 mm que puede corresponder a un linfonodo intrapulmonar. Banda atelectásica lingular inferior. No observo adenopatías mediastínicas. Aorta y arteria pulmonar de calibre y trayecto normal. Corazón de tamaño normal.

IMPRESIÓN:
Leve enfisema. Pequeño nódulo pulmonar sugerente de un linfonodo intrapulmonar.